TC de tórax
Descripción de hallazgos: Vía aérea principal permeable. Múltiples focos en vidrio esmerilado pequeños de morfología nodular periféricos en todos los lóbulos pulmonares. No se identifican imágenes de condensación. Bandas parenquimatosas en el lóbulo inferior derecho, que puede corresponder a atelectasias. Nódulo pulmonar sólido en el segmento basal posterior del lóbulo inferior izquierdo de 6 mm. No se observa derrame pleural. Grandes vasos mediastínicos de calibre normal. Algunos linfonodos mediastínicos de hasta 10 mm. Disminución difusa de la densidad hepática. Sin lesiones óseas de carácter agresivo.
Impresión diagnóstica: Neumonía multifocal con patrón típico de Covid 19. Nódulo pulmonar del lóbulo inferior izquierdo, de naturaleza indeterminada. Se sugiere controlar en 6 a 12 meses. Esteatosis hepática difusa.